TC DE TÓRAX
DESCRIPCIÓN DE HALLAZGOS: Examen técnicamente adecuado, con buena opacificación de la arteria pulmonar y sus ramas. Defecto de llene de la rama de arteria pulmonar para el segmento anterior del lóbulo superior derecho, compatibles con trombo de aspecto agudo. Tronco de la arteria pulmonar de 29 mm de diámetro, en el límite superior de la normalidad. Cámaras cardiacas de tamaño conservado, con relación VD/VI < 1. Ateromatosis coronaria Dilatación de la aorta ascendente, mide 41 mm, sin variación significativa. Calcificaciones parietales aórticas. Adenopatías paratraqueales inferiores derechas de hasta 11 mm de diámetro menor. Linfonodos mediastínicos e hiliares izquierdos calcificados sin cambios. Moderado derrame pleural izquierdo y leve a derecha, con componente cisural en este último.. No se observa neumotórax ni derrame pericárdico. Árbol traqueo-bronquial principal permeable. Las opacidades en vidrio esmerilado han aumentado en magnitud, actualmente comprometen todos los lóbulos pulmonares, la que se acompañan de bronquiolectasias. atelectasia casi completa del lóbulo inferior izquierdo y parcial del lóbulo inferior derecho. Esqueleto torácico sin lesiones. Catéter epicutáneo derecho con su extremo distal en la vena cava superior y sonda enteral a través de la tráquea avanzada hacia la cavidad abdominal, sin cambios.
IMPRESIÓN: Tromboembolismo pulmonar derecho segmentario de aspecto agudo, sin signos de sobrecarga ventricular derecha. Aumento de las opacidades en vidrio esmerilado que comprometen actualmente todos los lóbulos pulmonares, de aspecto inflamatorio - Infeccioso. Moderado derrame pleural izquierdo y leve a derecha con atelectasia casi completa del lóbulo inferior izquierdo y parcial del lóbulo inferior derecho. Dilatación de aorta ascendente, sin cambios. Ateromatosis aortocoronaria.